TC de tórax
Hallazgos: Leve ascenso diafragmático. Tráquea y bronquios principales permeables, con leve desplazamiento traqueal izquierdo por conglomerado adenopático. Persiste las incontables opacidades micronodulares bilaterales con mayor compromiso de lóbulos inferiores y superiores, asociado a engrosamiento septal irregular y algunas opacidades en vidrio esmerilado. No se han agregado focos de condensación. Múltiples adenopatías, algunas configurando conglomerados, que comprometen los espacios paratraqueales bilaterales superiores e inferiores, prevasculares, paraaórtico, hiliares bilaterales y de los grupos bronquiales segmentarios y subsegmentarios, con una lesión de mayor tamaño de hasta 47 x 39mm en situación paratraqueal derecha. Persisten también las adenopatías cervicales bajas, con algunas supraclaviculares a izquierda de hasta 20mm y algunas pequeñas paracardíacas y retrocrurales, sin cambios. No se ha agregado derrame pleural. Corazón de tamaño normal. Moderado derrame pericárdico sin variación. Arteria pulmonar de calibre normal, sin defectos de llene en arterias centrales. Aorta torácica de calibre normal. Desplazamiento anterior y a derecha de la vena cava superior por adenopatías. No se han agregado lesiones óseas agresivas evidentes.
Impresión: Incontables opacidades micronodulares bilaterales, signos de linfangitis carcinomatosa y múltiples adenopatías mediastínicas e hiliares bilaterales, de aspecto secundario. Moderado derrame pericárdico.